TC de tórax
Hallazgos: Se obtiene adecuado contraste del tronco pulmonar, el cual presenta un diámetro de 33 mm previo a su bifurcación, sin evidenciarse defecto de llene, ni tampoco a nivel de sus ramas principales ni segmentarias. Corazón aumentado de tamaño a expensas de cavidades derechas. Marcapasos transitorio con electrodo en ventrículo derecho. Aorta de trayecto y calibre normal con placas de ateroma cálcico difuso. Glándula tiroides aumentada de tamaño a expensas del lóbulo tiroideo derecho, con extensión intratorácica y múltiples nódulos heterogéneos, algunos calcificados. Linfonodos prevertebrales, pretraqueales y paraaórticos aumentados en número, menores a 10 mm. Arbol traqueobronquial permeable. Areas difusas de vidrio esmerilado sin áreas de condensación. Derrame pleural moderado a derecha.
Impresión: Examen negativo para TEP. Derrame pleural derecho. Ateromatosis cálcica de la aorta torácica. Las imágenes difusas en vidrio esmerilado podrian corresponder a relleno alveolar parcial en el contexto de edema pulmonar o falta de adecuada inspiración al momento del examen. Nódulos tiroideos bilaterales.